Informe de TC de tórax

Hallazgos:
Examen técnicamente algo limitado por artefactos de movimiento de respiración de la paciente. Buena opacificación de la arteria pulmonar y sus ramas. defectos de llene en ramas segmentarias del lobulo inferior derecho. Tronco de la arteria pulmonar de calibre aumentado, mide hasta 35 mm de diámetro. Cámaras cardiacas aumentadas de tamaño en forma generalizada. Aorta de calibre y trayecto conservado, con placas ateromatosas calcificadas. Ateromatosis coronaria calcificada. No se observan linfonodos mediastínicos mayores de 10 mm de diámetro menor. Superficies pleurales y pericardio sin alteraciones. Árbol traqueo-bronquial principal permeable, con algunas secreciones espumosas en la tráquea. Atelectasias lineales bibasales. Sin imágenes de condensación ni nódulos sospechosos. Fracturas por aplastamiento de T7 y T10.

Impresión diagnóstica:
enmbolia pulmonar de ramas segmentarias del lobulo inferior derecho. Cardiomegalia asociado a aumento de calibre de arteria pulmonar sugerente de hipertensión pulmonar. Ateromatosis aorto-coronaria. Atelectasias lineales bibasales. Fracturas por aplastamiento de T7 y T10.